Informe de TC de tórax

Hallazgos:
Vía aérea principal permeable. No se observa imágenes de condensación. Fenómenos atelectásicos en los lóbulos inferiores. No se observa derrame pleural. Grandes vasos mediastínicos de calibre conservado, con algunas placas de ateroma parietales aórticas. Corazón de tamaño normal. Calcificaciones en arterias coronarias. Linfonodo axilar derecho de 16 mm. Linfonodos periesofágicos de hasta 7 mm. Reservorio de quimioterapia en pared torácica anterior derecha con catéter con extremo en vena innominada derecha. Hernia hiatal por deslizamiento.

Impresión:
Linfonodos axilares derechos y periesofágicos aumentados de tamaño. Ateromatosis cálcica aórtica y arterias coronarias.